TC de tórax
Descripción de hallazgos: Vía aérea principal permeable. No se observa focos de condensación. Enfisema paraseptal y centrolobulillar bilateral. Fenómenos atelectásicos en los lóbulos inferiores. Persiste nódulo pulmonar sólido, de bordes espiculados, con broncograma aéreo en el segmento apical del lóbulo superior derecho, que impresiona de mayor tamaño y densidad que en estudio previo, mide aproximadamente 26 x 24 mm. Opacidades en vidrio esmerilado pulmonares bilaterales, asociadas a engrosamiento del intersticio axial bilateral. No se observa neumotórax ni derrame pleural. Aorta torácica aumentada de calibre, mide 42 mm en la porción ascendente y además presenta una dilatación focal en su porción descendente, a nivel de la aurícula izquierda, que no ha variado de tamaño, respecto a estudio previo. Placas calcificadas de ateroma aórticas y en tronco supraaórticos. Tronco de la arteria pulmonar aumentado de calibre hasta 36 mm. Corazón aumentado de tamaño, con extensas calcificaciones de arterias coronarias. Signos de cirugía de revascularización miocárdica. Linfonodos mediastínicos de hasta 10 mm, sin cambios. Lesiones focales renales bilaterales sin cambios. Fracturas costales derechas de aspecto antiguo. Aplastamiento de la plataforma superior de cuerpos vertebrales L1 y D3. Alambres de cerclaje esternales.
Impresión diagnóstica: Nódulo pulmonar derecho de aspecto sospechoso, de mayor tamaño que en estudio previo. Signos edema intersticial pulmonar bilateral. Enfisema pulmonar. Resto del examen sin cambios significativos.